Informe de TC de tórax

Descripción de hallazgos:
Se observa adecuada opacificación de la arteria pulmonar y sus ramas. Hay burbujas aéreas en la aurícula y ventrículo derechos y en el origen de la arteria pulmonar, no obstructivas, probablemente en contexto de instrumentalización vascular. No se observan imágenes luminales sugerentes de trombos. El tronco de la arteria pulmonar mide 22 mm. Corazón de tamaño normal, con relación VD/VI menor a 1. Calcificaciones en arterias coronarias. Aorta de calibre conservado, con placas de ateroma mixtas. Tubo orotraqueal a 25..mm de la carina, con tráquea y bronquios principales permeables. Engrosamiento de las paredes bronquiales y del intersticio pulmonar de aspecto secuelar, con algunas bandas de aspecto cicatricial, predominantemente en ambos lóbulos superiores y en la língula. Leve enfisema centroacinar en ambos lóbulos superiores. Patrón de atenuación en mosaico, con disminución de la vascularización en las zonas de menor atenuación. Nódulos calcificados en ambos lóbulos superiores de hasta 5 mm, de aspecto benigno. Opacidad nodular de 13 mm con broncograma aéreo y márgenes algo espiculados en el segmento ántero-medial del LII y otra de 20 mm en segmento basal posterior derecho. No se observan adenopatías mediastínicas ni hiliares. Mínimo derrame pericárdico y pleural bilateral. Sonda enteral con extremo en estómago. Catéter venoso subclavio izquierdo con extremo en vena cava superior. Enfisema en las partes blandas cervicales anteriores, sin colecciones adyacentes, que puede estar en contexto de punciones a este nivel. Estructura ósea sin hallazgos significativos.

Impresión:
Examen negativo para tromboembolismo pulmonar. Cambios secuelares pulmonares predominantemente en ambos lóbulos superiores y en la língula, con signos asociados de bronquiolitis constrictiva. Opacidades nodulares bilaterales que podrían ser de origen inflamatorio. Se sugiere controlar. Leve enfisema pulmonar. Mínimo derrame pleural y pericárdico. Ateromatosis aórtica y de arterias coronarias.